Tomografía computada de tórax

Hallazgos:
Vía aérea principal permeable. Escasas secreciones traqueales. Engrosamiento bronquial difuso. Bronquiectasias cilíndricas en los segmentos basales posteriores bilaterales de los lóbulos inferiores. No se observa imágenes de condensación. Nódulos pulmonares sólidos bilaterales, de 6 mm en el segmento basal lateral del lóbulo inferior derecho (imagen 195) y en el segmento basal lateral del lóbulo inferior izquierdo (imagen 216). Otros pequeños nódulos de hasta 4 mm bilaterales. Nódulo adosado a la cisura menor (imagen 105), de morfología poligonal, con aspecto de linfonodo intrapulmonar. Enfisema centroacinar leve. Grandes vasos mediastínicos de calibre y trayecto normales. Placas cálcicas aórticas en arco y porción descendente, y en origen de ambas arterias subclavias. Corazón de tamaño normal. Calcificaciones de arteria coronaria izquierda. Pericardio sin alteraciones. No se observa derrame pleural. No se observa linfonodos mediastínicos mayores de 10 mm. Pequeña hernia hiatal por deslizamiento.

Impresión diagnóstica:
Nódulos pulmonares bilaterales de naturaleza indeterminada. Leve enfisema pulmonar. Bronquiectasias bibasales. Ateromatosis aorto-coronaria. Pequeña hernia hiatal.